Hallazgos:
Tráquea y bronquios principales permeables. No se observan imágenes de condensación ni nódulos pulmonares sospechosos. Pequeño nódulo sólido subpleural de 3mm en lóbulo superior derecho (imagen 91), inespecífico. Grandes vasos mediastínicos de calibre y trayecto normales. Corazón de tamaño normal. Pericardio sin alteraciones. No se observa derrame pleural. No se identifican adenopatías mediastínicas. Linfonodos cervicales inferiores izquierdos con calcificaciones en cáscara de huevo, residuales. Tiroides de aspecto heterogéneo, con nódulos y calcificaciones bilaterales. Hernia hiatal por deslizamiento. Esqueleto torácico sin lesiones de aspecto infiltrativo evidente. Bloque vertebral T8 - T9 con fusión de los cuerpos, articulaciones interapofisarias y procesos espinosos, con un disco rudimentario.

Impresión:
Hernia hiatal. Nódulos y calcificaciones tiroideas bilaterales. Bloque vertebral T8-T9, posiblemente congénito.